Tomografía computada de tórax

Descripción de hallazgos:
Árbol tráqueo-bronquial principal permeable. Grandes vasos mediastínicos de trayecto y calibre normal. Placas ateromatosas calcificadas en arco aórtico y arterias coronarias. Pulmones bien insuflados, sin imágenes de condensación ni nódulos. Leve enfisema pulmonar de predominio paraseptal en los lóbulos superiores. No se observa derrame pleural. No se observa linfonodos mediastínicos aumentados de tamaño. Corazón de tamaño normal.

Impresión:
Enfisema pulmonar. Ateromatosis cálcica de la aorta y arterias coronarias.